Informe de TC de tórax
Descripción de hallazgos: Se logra adecuado contraste a nivel de arteria pulmonar y sus ramas segmentarias. Defectos de llene endoluminal parcial a nivel de la rama para el lóbulo inferior derecho, para las ramas segmentarias basales y especialmente en la rama para el segmento apical del lóbulo inferior, compatibles con trombos. Arteria pulmonar de calibre normal, mide hasta 22mm de diámetro máximo. La relación ventrículo derecho - ventrículo izquierdo es menor a 1 y no se observa desviación del tabique interventricular hacia la izquierda. Aorta toráxica, troncos arteriales supra aórticos y arteria pulmonar de calibre normales y permeables. Se identifica origen aberrante de arteria subclavia derecha. Corazón de tamaño normal, sin derrame pericardico. Árbol tráqueo-bronquial principal de calibre normal y permeable. Pulmones bien insuflados, sin condensación ni nódulos. No hay derrame pleural ni neumotórax. No se observa linfonodos mediastínicos mayores a 10 mm.
Impresión: Tromboembolismo pulmonar lobar y segmentario derecho.